TC de tórax
Descripción de hallazgos: Vía aérea central principal permeable. Algunas secreciones traqueobronquiales. No se identifican focos de condensación ni nódulos sospechosos. Tenues opacidades mal definidas en vidrio esmerilado asociado engrosamiento septal más evidentes en ambas regiones apicales y hacia las bases, hallazgos que pueden ser de origen congestivo. Atelectasia de los segmentos basales posterior y medial del lóbulo inferior derecho y subsegmentarias basales izquierdas. Leve derrame pleural bilateral, con densidad líquida y no loculado, algo mayor a derecha. Aorta torácica de calibre normal, con leve calcificación parietal en región sinusal, en aorta ascendente y descendente. Moderada calcificación del arco. Troncos vasculares supraaórticos de configuración habitual, con moderada calcificación en sus orígenes. Vía venosa subclavia derecha, con extremo distal en vena cava superior. No identifico adenopatías mediastínicas. Corazón de tamaño normal, con extensas calcificaciones en vasos coronarios y algunas en el plano valvular aórtico. Pericardio sin adherencias fijas a la pared anterior del tórax, con leve cantidad de líquido pericárdico. Dilatación del tronco de la arteria pulmonar, que alcanza 33 mm a nivel de su bifurcación. Esqueleto torácico sin lesiones agresivas evidentes. Un arco costal bífido a derecha, posiblemente constitucional. Cambios degenerativos en articulaciones costo-transversas.
Impresión: Enfermedad ateromatosa de vasos coronarios. Ateromatosis aórtica y de troncos supraaórticos, con leve calcificación de la región sinusal y en aorta ascendente. Leve derrame pericárdico. Dilatación del tronco de la arteria pulmonar. Discretos signos de congestión pulmonar.